Informe de TC de tórax

Hallazgos:
Árbol traqueo-bronquial principal permeable, con engrosamiento parietal bronquial difuso. Secreción en porción declive de la tráquea proximal. Disminución global del lóbulo inferior derecho asociado a foco de condensación subpleural del segmento basal posterior, con algunas calcificaciones en su espesor, asociado a bronquiolectasias e incurvación de las estructuras broncovasculares, de menor tamaño que en estudios previos, mide 54 x 22 mm. Pequeños nódulos pulmonares sólidos, de 5 mm en el segmento posterior del LSD (imagen 176), de 3 mm en el segmento ápico-posterior del LSI (imagen 87), en el segmento superior del LII de 6 mm (imagen 180) y subpleurales dos de 5 mm (imagen 189) y uno de 3 mm (imagen 197). Opacidades reticulares subpleurales difusas bilaterales sin cambios significativos, sin panalización ni bronquiectasias por tracción. Persiste escaso derrame y engrosamiento pleural derecho. Finas calcificaciones pleurales izquierdas, sin cambios. Corazón aumentado de tamaño globalmente. Calcificaciones coronarias y del plano valvular aórtico. Escaso derrame pericárdico. Grandes vasos mediastínicos sin variaciones. Tronco de la arteria pulmonar de 29 mm. Ateromatosis mixta aórtica y de vasos supraaórticos. Linfonodos parcialmente calcificados subaórticos, pretraqueales derechos, hiliares bilaterales y paraesofágicos, de hasta 13 mm. Esqueleto torácico sin lesiones infiltrativas ni traumáticas. Cambios degenerativos en columna dorsal. Pequeña hernia hiatal.

Impresión:
Foco de condensación pulmonar derecho compatible con atelectasia redonda. Adenopatías hiliares y mediastínicas parcialmente calcificadas, sin variaciones. Retículo periférico bilateral inespecífico sin variaciones Pequeños nódulos pulmonares bilaterales, sin cambios. Cardiomegalia global. Ateromatosis aorto-coronaria. Hernia hiatal.